Hallazgos:
Vía aérea principal permeable. No se observa focos de condensación. Engrosamientos pleuroparenquimatosos apicales bilaterales. Numerosos nódulos pulmonares bilaterales sólidos de distribución al azar, la mayoría de mayor tamaño que en examen previo, p.ej., un nódulo peribroncovascular del segmento basal lateral del lóbulo inferior izquierdo, mide 14 mm y medía 9 mm y otro de la língula que medía 10 mm ahora mide 13 mm. No se identifica derrame pleural. Grandes vasos del mediastino de calibre conservado. Reservorio de quimioterapia en región pectoral izquierda, con extremo de catéter en vena cava superior. Corazón de tamaño normal, no se observa derrame pericárdico. No se observa linfonodos intratorácicos mayores de 10 mm. Esqueleto torácico sin lesiones de tipo infiltrativo.

Impresión diagnóstica:
Nódulos pulmonares bilaterales compatibles con implantes secundarios, de mayor tamaño que en examen previo.